HALLAZGOS: Árbol traqueo- bronquial principal permeable. Secreciones a nivel de la tráquea. Tubo de traqueostomía bien posicionado. Opacidades nodulares alargadas bilaterales de distribución periférica que compromete mayormente el lóbulo inferior izquierdo y el lóbulo medio, con aspecto de impactación mucosa bronquial y en bronquiectasias, marginadas por opacidad en vidrio esmerilado. Condensación atelectásica parcial de los segmentos basales del lóbulo inferior izquierdo, con bronquios ocupados por secreción. No se observa derrame pleural. Corazón de tamaño normal. No se observa derrame pericárdico. Grandes vasos mediastínicos de trayecto y calibre normales. Catéter venoso central derecho con extremo distal en vena subclavia. No se observa adenopatías mediastínicas. Adenopatías axilares izquierdas de hasta 16 mm.
IMPRESIÓN: Focos aspecto inflamatorio - Infeccioso centrados en la vía aérea. Adenopatías axilares izquierdas.